TC de tórax

Hallazgos:
El tronco de la arteria pulmonar se observa de calibre normal. Se obtiene contraste adecuado en la arteria pulmonar y sus ramas. No se observa imágenes de trombo. Cámaras cardiacas de tamaño normal. Relación ventrículo derecho, ventrículo izquierdo menor a 1. Finas bandas atelectásicas en las bases pulmonares particularmente a izquierda. Arbol traqueo bronquial permeable. Grandes vasos mediastínicos sin alteraciones.

Impresión:
Examen negativo para tromboembolismo pulmonar.